TC de tórax
Hallazgos: Árbol traqueo-bronquial principal permeable. Pulmones adecuadamente insuflados, sin imágenes de condensación. Granulomas calcificados bilaterales, el mayor de 9 mm en el lóbulo inferior izquierdo. Nódulo sólido de 4 mm en el lobulo superior derecho (imagen 38). Superficies pleurales y pericardio sin alteraciones. No se observa derrame pleural. Corazón de tamaño normal. Calcificaciones coronarias y del plano valvular aórtico. Aorta y arteria pulmonar de calibre normal. No se observa adenopatías mediastínicas. Placas parietales aórticas calcificadas. Esqueleto torácico sin lesiones óseas traumáticas ni infiltrativas, con marcados cambios degenerativos. Esteatosis hepática difusa. Divertículos de colon, sin signos de complicación.
Impresión diagnóstica: Ateromatosis cálcica aorto-coronaria y calcificaciones del plano valvular aórtico. Granulomas calcificados bilaterales pulmonares. Nódulo pulmonar solido subcentimétrico derecho de naturaleza indeterminada.